Informe de TC de tórax
Hallazgos: Examen técnicamente adecuado, con buena opacificación de la arteria pulmonar y sus ramas. No se observan defectos de llene en el árbol arterial pulmonar compatibles con trombos. Tronco de la arteria pulmonar de 28 mm de diámetro. Resto de los grandes vasos mediastínicos de trayecto y calibre normal. Cámaras cardiacas de tamaño conservado, con relación VD/VI < 1. Sin derrame pericárdico. No se observan adenopatías mediastínicas. Vía aérea central permeable. Vidrio esmerilado en todos los lóbulos pulmonares de predominio periférico en lóbulos superiores y lóbulo inferior izquierdo y de predominio peribroncovascular en lóbulo inferior derecho. Se asocia a focos de condensación que predominan en el lóbulo inferior derecho con un patrón perilobulillar. Otros escasos focos de condensación en lóbulo inferior izquierdo y ambos lóbulos superiores. No se identifica derrame pleural ni neumotórax. Esqueleto torácico sin lesiones óseas de aspecto agresivo Hígado con aumento de tamaño cisural y del lóbulo caudado como signos de daño hepático crónico. Clips metálicos en lecho vesicular. Leve dilatación esofágica de causa no evidente. Estómago colapsado de pared no evaluable.
Impresión: Examen sin evidencias de tromboembolismo pulmonar. Neumonía multifocal con patrón altamente sugerente de COVID-19. Signos de daño hepático crónico. Leve dilatación esofágica, de causa no evidente.